TOMOGRAFÍA COMPUTADA DE TÓRAX

HALLAZGOS:
Árbol tráqueo-bronquial principal permeable. Grandes vasos mediastínicos de trayecto y calibre normal, gruesas calcificaciones parietales aórticas. Pulmones hipoinsuflados, sin imágenes de condensación ni nódulos. Discreto derrame pleural bilateral. Algunos linfonodos precarinales levemente aumentados de tamaño, alcanzan hasta 12 mm en su diámetro menor. Corazón de tamaño normal. Gruesas calcificaciones en la válvula aórtica. Imágenes de aspecto quístico renales bilaterales, la mayor de ellas de 20 mm a izquierda. Dilatación de la vía biliar intra y extrahepática que alcanza los 12 mm en el colédoco intrapancreático.

IMPRESIÓN:
El ensanchamiento mediastínico está dado por estructuras vasculares. No hay evidencias de masas en el mediastino. Leve derrame pleural bilateral. Valvulopatía aortica.